INFORME DE TC DE TÓRAX

HALLAZGOS:
Árbol traqueo-bronquial principal permeable. Disminución del volumen pulmonar. Persisten el extenso retículo y vidrio esmerilado asociado a numerosas bronquiectasias y bronquiolectasias por tracción, con compromiso periférico y peribroncovascular mayor hacia las bases, dondese aprecia extensa panalización de ambos lóbulos inferiore. En este control se han agregado también algunas áreas de panalización en el lóbulo superior derecho y mayor número de bronquiectasias por tracción y quistes subpleurales en ambos lóbulos superiores. Nódulo sólido de 6 mm en segmento basal posterior del lóbulo inferior derecho (imagen 147), sin cambios. No se observa derrame pleural. Pericardio fino. Corazón de tamaño conservado. Tronco de arteria pulmonar dilatado, mide 38 mm. Restantes grandes vasos mediastínicos de calibre conservado, con algunas placas parietales calcificadas en aorta. Algunos linfonodos mediastínicos discretamente aumentados de tamaño, sin cambios. Pequeña hernia hiatal por deslizamiento. No se observa lesiones óseas infiltrativas en esqueleto torácico. Resto del estudio sin variación.

IMPRESIÓN:
Enfermedad pulmonar intersticial fibrosante, que ha progresado significativamente respecto a examen previo. Dilatación del tronco arterial pulmonar, como signo de hipertensión pulmonar. Nódulo pulmonar derecho, estable. Ateromatosis aórtica. Hernia hiatal.